TC DE TÓRAX
HALLAZGOS: Vía aérea central permeable. En comparación a estudio previo persisten masas pulmonares paramediastínica del lóbulo superior derecho y en ambos lóbulos inferiores, cavitadas, cuyo tamaño no ha variado en forma significativa, así mismo persisten los múltiples nódulos pulmonares bilaterales, los que han disminuido levemente de tamaño, por ejemplo nódulo sólido en el segmento ápico posterior del lóbulo superior izquierdo mide 10 mm v/s 12 mm en estudio previo, nódulos cavitados de la língula mide 16 mm v/s 18 mm en estudio previo. Áreas de aumento de la densidad en vidrio esmerilado, en el segmento anterior del lóbulo superior derecho no evidente en estudio previo, y para mediastínicas bilaterales, sin cambios significativos. Moderado derrame pleural bilateral, el cual a aumentado al comparar con estudio previo. Adenopatías mediastínicas sub carinales y en la región aorto pulmonar, de hasta 20 mm, sin variaciones significativas. Las imágenes del abdomen superior muestran adenopatías en torno al tronco celíaco y curvatura menor del estómago. Pericardio fino, sin derrame significativo.
IMPRESIÓN: Masas y nódulos pulmonares, la mayoría cavitados asociados a adenopatías mediastínicas, la mayor parte de las lesiones pulmonares permanece estable, algunas han disminuido levemente de tamaño al comparar con estudio previo. Derrame pleural bilateral, de mayor cuantía que en estudio previo. Adenopatías retroperitoneales.